TC de tórax

Descripción de hallazgos:
Árbol tráqueo-bronquial principal permeable. Grandes vasos mediastínicos de trayecto y calibre normal. Pulmones bien insuflados, sin imágenes de condensación ni nódulos. Derrame pleural leve basal derecho. Atelectasia pasiva basal izquierda. No se observan linfonodos mediastínicos aumentados de tamaño. Engrosamiento del asta lateral izquierda del timo que puede corresponder a hiperplasia tímica. Engrosamiento de partes blandas perivertebrales mal delimitadas, que puede corresponder a hematopoyesis extramedular. Corazón de tamaño normal. Nódulo subcutáneo paraesternal mal delimitado de 8 mm. Adenopatias paracardiacas hacia anterior de hasta 15 mm.

Impresión:
Adenopatias paracardiacas.Derrame pleural basal derecho leve. Atelectasia pasiva basal izquierda. Hiperplasia tímica. Engrosamiento de partes blandas perivertebrales que puede corresponder a hematopoyesis extramedular. Nódulo subcutáneo paraesternal.